TC de tórax
Hallazgos: Árbol traqueo-bronquial principal permeable. Pulmones adecuadamente insuflados, sin imágenes de condensación ni nódulos. Fina banda atelectasica basal izquierdo. Superficies pleurales y pericardio sin alteraciones. Corazón de tamaño normal. Se observa persistencia en el aumento del tamaño del timo, sin cambios respecto a examen previo. Grandes vasos mediastínicos de trayecto y calibre normales. No se observan linfonodos mediastínicos aumentados de tamaño. Esqueleto torácico sin lesiones.
Impresión: Examen sin evidencias de diseminación torácica de patología de base. Aspecto de hiperplasia del timo, sin cambios.